TC de tórax

Hallazgos:
El lóbulo superior derecho persiste disminuido de volumen, con ocupación del espacio aéreo periférico. Las bronquiectasias tienen sus paredes significativamente engrosadas y hay impactación mucosa de la vía aérea distal. En el LID las bronquiectasias persisten pero hay pocos cambios, sólo destaca un mayor engrosamiento bronquial. En la língula las bronquiectasias persisten de similares características, pero es más evidente la impactación mucosa. En el LII hay una pequeña condensación central, menor que en estudio del año 2012 y las bronquiectasias tienen impactación mucosa distal. El nódulo del LID no presenta cambios. Superficies pleurales lisas, sin derrame. Corazón de tamaño normal. Pericardio sin alteraciones. Grandes vasos mediastínicos de trayecto y calibre conservado. Linfonodos mediastínicos hiliares sin alteraciones, sin cambios con respecto al examen previo.

Impresión:
Bronquiectasias multisegmentarias, con signos inflamatorios moderados e impactación mucosa de la vía aérea distal. Atelectasia parcial del lóbulo superior derecho y condensación, sin variaciones significativas. Focos de ocupación del espacio aéreo en el LII de menor cuantía que en examen anterior. Nódulo descrito previamente sin cambios.